TOMOGRAFÍA COMPUTADA DE TÓRAX

HALLAZGOS:
Tráquea y bronquios principales permeables. Algunas dilataciones bronquiales cilíndricas bilaterales y leve engrosamiento parietal bronquial difuso. Derrame pleural bilateral moderado, con densidad de agua y sin signos de complicación. Atelectasia parcial de los segmentos basales de los lóbulos inferiores y atelectasias subsegmentarias ápico- posteriores en el lóbulo superior izquierdo. Disminución considerable de tamaño del nódulo alargado y de las densidades centrolobulillares en el segmento superior del lóbulo inferior derecho. Algunos nodulillos centrolobulillares periféricos en el segmento posterior del lóbulo superior derecho y en la língula. Cisura accesoria en el lóbulo superior izquierdo, como variante anatómica. Pequeño nódulo pulmonar calcificado lingular, benigno. No se observan nuevos focos de condensación. Leve enfisema centrolobulillar y paraseptal. Corazón con dilatación de la aurícula izquierda. Calcificación del anillo mitral. Leve derrame pericárdico. También hay dilatación y adelgazamiento apical del VI, posiblemente secuela de infarto. Pequeña calcificación en mediastino anterior, inespecífica. Grandes vasos mediastínicos permeables y de calibre conservado. Ateromatosis calcificada aortocoronaria . No se identifican linfonodos mediastínicos aumentados de tamaño. Sonda de alimentación avanzada hacia el abdomen. Cambios postuirúrgicos de gastrectomía parcial, medio de contraste intraesofágico, no se observan filtraciones torácicas No se observan lesiones óseas destructivas. Enfisema leve de partes blandas torácico y cervical inferior, en contexto postquirúrgico.

IMPRESIÓN:
Derrame pleural bilateral moderado. Disminución significativa del foco inflamatorio del lóbulo inferior izquierdo. Enfisema pulmonar. Ateromatosis aortocoronaria. Dilatación de cavidades cardíacas izquierdas. Leve derrame pericárdico.